Hallazgos:
Árbol traqueobronquial principal permeable. No se observan focos de condensación ni nódulos sospechosos. Bandas atelectásicas bibasales. Mínima cantidad de líquido pleural bilateral. Corazón de tamaño normal. Grandes vasos mediastínicos de calibre y trayecto conservado. No se observa linfonodos mediastínicos mayores a 10 mm de diámetro. Se observa fractura reciente en el tercer arco costal anterior derecho . En el lóbulo tiroideo derecho se observa nódulo de 10 mm de diámetro.

Impresión:
Fractura en tercer arco costal anterior derecho. Mínima cantidad líquido pleural y atelectasias basales. Nódulo tiroideo derecho.